Descripción de hallazgos: Árbol tráqueo bronquial principal permeable. No se observa foco de condensación. Nódulo pulmonar calcificado de 3 mm en el segmento posterior del lóbulo superior derecho (Imagen 145), sin cambios. No se observa otros nódulos. Superficies pleurales y pericárdicas sin alteraciones. Corazón de tamaño normal. Grandes vasos mediastínicos de calibre y trayecto conservado. No se observa linfonodos mediastínicos mayores de 10 mm de diámetro menor. No se observa lesiones traumáticas ni destructivas evidentes en el esqueleto torácico. Reservorio de quimioterapia en la pared torácica derecha con catéter venoso central con su extremo distal en vena cava superior.
Impresión: Nódulo pulmonar derecho calcificado, sin cambios.